Informe de TC de tórax

Hallazgos:
Tráquea y bronquios principales permeables. Leve engrosamiento de las paredes bronquiales en lóbulos inferiores y secreciones en la vía aérea central. No se observa focos de condensación. Patrón micronodular bilateral que compromete las superficies pleurales, mayor a derecha, con predominio en los lóbulos superiores y micronódulos agrupados en la cisura mayor y en el lóbulo superior derecho. Retículo intralobulillar asociado en algunas áreas a opacidades en vidrio esmerilado que se distribuyen de forma bilateral, periférica y mayoritariamente en las bases pulmonares. No se observa panal ni bronquiolectasias por tracción. Nódulo pulmonar de 4 mm en segmento basal lateral del LII (Imagen 186). No se observa nódulos sospechosos. Imagen quística de 12 mm en segmento basal lateral del LID, inespecífica. No se observa derrame pleural. Grandes vasos mediastínicos de calibre normal. Ateromatosis aórtica calcificada. Corazón de tamaño normal. Calcificaciones en arterias coronarias. No se observa derrame pericárdico. Adenopatía paratraqueal inferior derecha de 11 mm. . Varios linfonodos mediastínicos presenta tenue calcificación central. Cambios degenerativos en columna dorsal. No s observa lesiones óseas infiltrativas.

Impresión:
Patrón micronodular perilinfático pulmonar bilateral de predominio en lóbulos superiores sugerente de neumoconiosis, asociado a signos de fibrosis pulmonar leve. Ateromatosis aortica y coronaria.